TC DE TÓRAX

HALLAZGOS:
Árbol traqueo-bronquial principal permeable. Algunas atelectasias subsegmentarias en ambos lóbulos inferiores, de predominio a derecha. con escaso enfisema paraseptal en el segmento superior del mismo lóbulo. No se observa sin imágenes de condensación ni nódulos. Superficies pleurales y pericardio sin alteraciones. Corazón de tamaño normal. No es posible evaluar la presencia de un aneurisma del ventrículo izquierdo en este estudio sin contraste. Grandes vasos mediastínicos de trayecto y calibre normales. No se observan linfonodos mediastínicos aumentados de tamaño. Esqueleto torácico sin lesiones traumáticas ni infiltrativas evidentes.

IMPRESIÓN:
Atelectasias subsegmentarias en ambos lóbulos inferiores, de predominio a derecha.